Tomografía computada de tórax
Descripción de hallazgos: Arbol tráqueo-bronquial principal permeable. No se observan imágenes de condensación, derrame pleural ni neumotórax. No se observan nódulos pulmonares de aspecto sospechoso. Pleura fina. Grandes vasos mediastínicos de calibre y trayecto normal. La aorta ascendente mide 33 mm y el tronco de la arteria pulmonar 25 mm. No se observan placas de ateroma. Corazón de tamaño normal. Pericardio fino. No se observan linfonodos mediastínicos aumentados de tamaño. A nivel del cuerpo de D3, se observa una lesión de aspecto lítico, con gruesas trabéculas en su espesor, de disposición céfalo caudal, sin masa de partes blandas adyacentes, compatible con un hemangioma.
Impresión diagnóstica: Examen sin hallazgos significativos.